TC de tórax
Hallazgos: Árbol tráqueo-bronquial principal permeable. Grandes vasos mediastínicos de trayecto y calibre normal. Pulmones poco insuflados. Nódulo pulmonar ubicado en la língula de 2 mm (imagen 155), y otro en ele segmento apicoposterior izquierdo de 2 mm (imagen 116). Ascenso del hemidiafragma izquierdo, con atelectasia parcial de la língula y el lóbulo inferior izquierdo. No se observa derrame pleural. No se observa linfonodos mediastínicos aumentados de tamaño. Corazón de tamaño normal. Aorta, coronarias y vasos supra aórticos con calcificaciones parietales. Espondilosis dorsal. Incidentalmente en imágenes de abdomen superior se observa hidronefrosis a izquierda.
Impresión diagnóstica: Elevación de hemidiafragma izquierdo, atelectasia compresiva de língula y lóbulo inferior izquierdo. Nódulos pulmonares de naturaleza indeterminada. Ateromatosis aorto coronaria y de vasos supraorticos. Hidronefrosis izquierda.